Descripción de hallazgos: Árbol traqueo-bronquial principal permeable. Pulmones parcialmente insuflados, sin imágenes de condensación ni nódulos. Atelectasias subsegmentarias bibasales, que se resuelven en adquisición en prono. Superficies pleurales y pericardio sin alteraciones. Corazón de tamaño normal. Grandes vasos mediastínicos de trayecto y calibre normales. No se observan linfonodos mediastínicos ni axilares aumentados de tamaño. Esqueleto torácico sin lesiones agresivas.
Impresión: Examen sin signos de diseminación de primario conocido en seguimiento.